Informe de TC de tórax
Hallazgos: Tráquea y bronquios permeables, de calibre normal. Pulmones hipoinsuflados, sin focos de condensación ni nódulos mayores de 3 mm. Opacidades hipoventilatorias basales posteriores bilaterales. No se observa derrame pleural. Grandes vasos de trayecto y calibre conservado. El tronco de la arteria pulmonar mide 22 mm. Corazón aumentado de tamaño principalmente a expensas de las cavidades derechas, con reflujo del medio de contraste a las venas hepáticas las cuales se observan moderadamente dilatadas. Linfonodos hiliares y mediastínicos de tamaño normal. Ascitis.
Impresión: Cardiomegalia. Signos de insuficiencia cardiaca derecha. No se observan signos de disección aórtica.